Hallazgos:
Tráquea y bronquios principales permeables. No se observa focos de condensación pulmonares. Dos nódulos pulmonares en los segmentos superior y basal lateral del lóbulo inferior derecho, miden 4 y 3 mm (imágenes 120 y 139), sin cambios. No se observa nuevos nódulos pulmonares. Pleura y pericardio sin alteraciones. Corazón de tamaño normal. Grandes vasos mediastínicos de calibre y trayecto normales. Linfonodos mediastínicos e hiliares menores de 10 mm. No se observan lesiones óseas destructivas. Bocio a expensas del lóbulo tiroideo derecho, con nódulo hipodenso de 6 mm. Catéter venoso central con reservorio en hemitórax superior derecho y extremo distal en aurícula derecha.

Impresión diagnóstica:
Pequeños nódulos pulmonares derechos sin cambios. Bocio y nódulo tiroideo derecho.